Hallazgos:
Vía aérea: sin alteraciones. Pulmon: sin alteraciones Mediastino: sin alteraciones. Aorta y arteria pulmonar de calibre normal. Placa calcificada en aorta descendente proximal. No se observa remanente tímico Corazón: tamaño y configuración normal Esófago: sin alteraciones Columna: imagen de hemangioma en el cuerpo de T12